Tomografía computada de tórax
Hallazgos: Tráquea permeable. Masa de partes blandas que compromete el mediastino anterior y medio, de contenido y realce heterogéneos, con áreas hipodensas en su interior que podrían corresponder a zonas necróticas o quísticas, que mide aproximadamente 110 x 100 x 137 mm en sus diámetros transverso, anteroposterior y cefalocaudal, respectivamente y se asocia a numerosas adenopatías supraclaviculares, del espacio prevascular, paraaórtico y subcarinales. Esta masa contacta extensamente la pared anterior torácica, raíz aórtica, aorta ascendente e impronta la porción superior de la aurícula derecha, obliterando el lumen de la vena cava superior y venas braquiocefálicas con prominencia del sistema ácigos-hemiácigos de forma compensatoria. La lesión comprime las estructuras broncovasculares hiliares, caracterizado por marcada disminución de volumen de la arteria pulmonar derecha que presenta calibre de 3 mm y arteria interlobar, asociado a lumen filiforme de los vasos para los segmentos superiores, además de obliterar el drenaje de la vena pulmonar superior derecha. Comprime gran parte de los bronquios principales del pulmón derecho, generando atelectasia del lóbulo medio, y focos de atelectasias subsegmentarias en lóbulo superior e inferior de este lado. Patrón nodular centrolobulillar asociado a árbol en brote, principalmente en segmento anterior del LSD y segmento basal medial del LID. Derrame pericárdico de cuantía moderada. Superficies pleurales sin alteraciones. Corazón de tamaño normal. Vasos supraaórticos de trayecto y calibre normales. Esqueleto torácico sin lesiones traumáticas ni infiltrativas evidentes.
Impresión: Masa de partes blandas de aspecto neoplásico de mediastino anterior y medio que comprime y oblitera estructuras broncovasculares según lo descrito, asociado a cambios atelectásicos.Numerosas adenopatías de los espacios subcarinales, paraaórticos, prevasculares y supraclaviculares. Considerar origen linfoproliferativo como posible etiología. Nódulos centrolobulillares y algunos con patrón en árbol en brote, inespecíficos, podrían corresponder a cambios inflamatorios. Derrame pericárdico de moderada cuantía.